TOMOGRAFÍA COMPUTADA DE TÓRAX
HALLAZGOS: Árbol traqueo-bronquial principal permeable. Persisten los signos de edema pulmonar caracterizados por engrosamiento septal liso de predominio en ambos ápices y bases, asociado a áreas parcheadas de vidrio esmerilado. No se identifican imágenes de condensación ni nódulos sospechosos. Escaso derrame pleural bilateral. Aumento global de tamaño del corazón, de predominio de cámaras derechas. Calcificación coronaria y de planos valvulares aórtico, mitral y pulmonar. Pericardio sin alteraciones. Foco de adelgazamiento e hipodensidad en la pared septoapical del VI, posiblemente secuela de infarto. Aumento de calibre del tronco de la arteria pulmonar, mide 39 mm. Resto de los grandes vasos mediastínicos de trayecto y calibre normales. Calcificación parietal aórtica y de vasos supraaórticos. Adenopatía paratraqueal derecha de 14 mm, sin cambios. No se observan otros linfonodos mediastínicos aumentados de tamaño. Esqueleto torácico sin lesiones traumáticas. Aumento de la densidad de las plataformas vertebrales, como signo de hiperparatiroidismo secundario. Aumento de tamaño de la glándula tiroides.
IMPRESIÓN DIAGNÓSTICA: Persisten signos de edema pulmonar asociado a escaso derrame pleural bilateral. Signos de hipertensión pulmonar. Resto del estudio sin cambios significativos.